Descripción de hallazgos:
Vía aérea principal permeable. Tubo endotraqueal a 24 mm de la carina. Secreciones en bronquio fuente izquierdo. Leve aumento del derrame pleural derecho, el que además presenta burbujas de gas, realce pleural y signos de loculación. No han aparecido focos de condensación. Se mantienen las atelectasias de lóbulos inferiores. Neumotórax laminar derecho residual. Colecciones líquidas supraclaviculares, de mayor tamaño a derecha, que alcanzan los músculos cervicales laterales y pectoral a derecha, descienden siguiendo el trayecto de músculos escalenos, parcialmente delimitables por este método, presenta fino realce periférico y lobulaciones, a derecha alcanza el nivel de la arteria subclavia. Ha disminuido la colección líquida periesofágica inferior. Los drenajes pleuromediastínicos derechos se mantienen sin cambios. Pequeñas adenopatías hiliares a derecha hasta 10 mm. Leve disminución del enfisema de partes blandas de la pared toracoabdominal derecha. Se instalado un segundo catéter central izquierdo, con extremo distal en el cayado de la vena ácigos. Líquido peritoneal laminar perihepático y gotiera parietocólica izquierda. Sin lesiones óseas erosivas. Resto sin variaciones significativas que consignar.

Impresión:
Derrame pleural bilateral, complicado a derecha, con caracteres de exudado loculado. Colecciones líquidas de partes blandas musculares cervicales inferiores, mayor a derecha, según lo descrito. Adenopatías hiliares derechas. Mínima ascitis.